TC de tórax
Antecedentes: Hemotórax recidivado. Neumotórax. Se dispone examen previo del 21-6-19 para comparar.
Descripción de hallazgos: Vía aérea principal permeable. Escasas secreciones traqueales. Tubo endotraqueal a 75 mm de la carina. Se ha instalado un tubo de drenaje pleural izquierdo con extremo en el receso costofrénico inferomedial izquierdo. El Hidroneumotórax izquierdo ha disminuido de cuantía, siendo actualmente leve, con mínima hiperdensidad espontánea del líquido hacia posterior. El derrame pleural derecho moderado, similar a previo, no loculado. El pericardio fino. Corazón de tamaño conservado. Válvula aórtica protésica. Grandes vasos mediastínicos son de calibre normal. Tronco de la arteria pulmonar es de 27 mm de diámetro. Ateromatosis aorto-coronaria y de vasos supraaórticos. Linfonodo paratraqueal superior izquierda de 9 mm (previo13 mm). Se han instalado catéteres venosos centrales, uno izquierdo con extremo en aurícula derecha y uno derecho con extremo en vena braquiocefálica derecha. Alambres de esternotomía continuos y sin complicaciones. Sonda enteral con extremo infra-diafragmático. Persisten las atelectasia de língula y lóbulo inferior izquierdo. El vidrio esmerilado difuso de ambos lóbulos superiores ha disminuido. No se han agregado focos de condensación. Resto del estudio sin cambios.